Hallazgos: Pulmones levemente hipoinsuflados. Vía aérea central principal permeable. No se observan nódulos pulmonares sospechosos mayores 5 mm. Algunos nódulos calcificados bilaterales, benignos. Pequeños focos de condensación peribronquiales, de relleno alveolar y opacidades en vidrio esmerilado que comprometen principalmente el lóbulo inferior derecho y en menor cuantía en lóbulo inferior izquierdo. Discreto engrosamiento septal liso bilateral, posiblemente congestivo. Trazas de enfisema centroacinar. Engrosamiento pleuroapical izquierdo con pequeña calcificación de aspecto cicatricial. Leve derrame pleural derecho y laminar izquierdo, este último con un lóculo intracisural. Pericardio leve cantidad líquido pericárdico. Corazón aumentado de tamaño con dilatación de cavidades izquierdas. Mínima cantidad líquido pericárdico. Extensas calcificaciones y stents en vasos coronarios. Aorta torácica de calibre conservado, con algunas calcificaciones en el arco y aorta descendente. Tronco la arteria pulmonar levemente dilatado, mide 32 mm. Calcificaciones parietales en troncos vasculares supraaórticos. Adenopatías paratraqueales derechas e hiliar izquierda de hasta 13 mm. Linfonodos calcificados paratraqueales superiores e hiliares derechos. Aumento de tamaño difuso de la glándula tiroides. Esqueleto torácico sin lesiones agresivas.
Impresión: Focos de condensación bilateral con mayor compromiso del lóbulo inferior derecho, de aspecto inflamatorio infeccioso. Trazas de enfisema. Leve derrame pleural derecho y laminar izquierdo con un lóculo intracisural. Dilatación de cavidades izquierdas. Mínimo derrame pericárdico. Algunos signos de congestión pulmonar. Enfermedad ateromatosa aórtica y coronaria. Adenopatías paratraqueales e hiliares, posiblemente reactivas. Bocio.